TC de tórax
Descripción de hallazgos: Vía aérea principal permeable, secreciones en el lumen de los bronquios principales. Engrosamiento parietal bronquial difuso. Enfisema pulmonar paraseptal leve y centrolobulillar moderado. No se observa focos de condensación ni nódulos de carácter sospechoso. Algunas bronquiolectasias por tracción y escasas opacidades reticulares subpleurales en el aspecto lateral de la base pulmonar izquierda, no se observa panal. No se identifica neumotórax ni derrame pleural. Grandes vasos mediastínicos de calibre normal. Extensas calcificaciones parietales aórticas y en troncos supraaórticos. Corazón de tamaño normal. Calcificaciones coronarias y en el anillo mitral. Leve a moderado derrame pericárdico. Pequeña hernia hiatal por deslizamiento. No se observaron adenopatías. Esqueleto torácico sin lesiones de carácter agresivo. Calcificaciones mamarias bilaterales. Nódulo hipodenso exofítico renal izquierdo, pudiera corresponder a quiste. Numerosos divertículos en las porciones visibles del colon, sin signos de complicación.
Impresión diagnóstica: Leve a moderado derrame pericárdico. Enfisema pulmonar y algunos signos de enfermedad pulmonar intersticial. Ateromatosis aortocoronaria.